Tomografía computada de tórax

Descripción de hallazgos:
Examen técnicamente adecuado, con buena opacificación de la arteria pulmonar y sus ramas. No se observan defectos de llene endovasculares en el árbol arterial pulmonar compatibles con trombos. Tronco de la arteria pulmonar de 28 mm de diámetro. Relación VD/VI igual a 1. Grandes vasos mediastínicos sin alteraciones. Linfonodos mediastínicos de tamaño normal. Corazón aumentado de tamaño. Pericardio sin alteraciones. Árbol traqueo-bronquial principal permeable. Pulmones hipoinsulados. Se observan imágenes de relleno alveolar asociado a opacidades en vidrio esmerilado en LSI y segmentos basales de LII. Focos de condensación atelectásica en segmentos basal lateral y basal posterior izquierdos. Moderado derrame pleural izquierdo y leve derrame derecho. Esqueleto torácico sin lesiones. Catéter yugular derecho con un defecto de 5 mm. en torno a su porción proximal, sugerente de trombo adherido.

Impresión:
Examen sin signos actuales de tromboembolismo pulmonar. Condensación multifocal en campo izquierdo. Focos de condensación atelectásica basales bilaterales mayores a izquierda, asociados a moderado derrame pleural izquierdo y leve derrame a derecha. Pequeño trombo adherido a catéter yugular izquierdo. Cardiomegalia.